TC de tórax
Descripción de hallazgos: Arbol traqueobronquial principal permeable. No se observan imágenes de condensación. Numerosos nódulos pulmonares bilaterales con distribución al azar, no visualizados en examen previo, los mayores de hasta 11 mm en segmento anterior del lóbulo superior derecho, lóbulo medio y língula. Atelectasias subsegmentarias bibasales. Superficies y pericardio sin alteraciones. Corazón de tamaño normal. Calcificaciones parietales en aorta, troncos supraaórticos y coronarias. El resto de los grandes vasos mediastínicos son de calibre y trayecto conservado. Adenopatía mediastínica aortopulmonar de 16 mm, subcarinales periesofágicas. Adenopatías paracardiaca de 18 mm. Reservorio de quimioterapia en pared torácica izquierda con extremo distal en vena cava superior. Lesiones óseas líticas, la más destacada en cuerpo de T3 y elementos laterales de C7 a derecha.
Impresión: Nódulos pulmonares bilaterales compatibles con metástasis. Adenopatías mediastínicas. Metástasis óseas.